TOMOGRAFÍA COMPUTADA DE TÓRAX

ANTECEDENTES:
Cáncer gástrico, evaluar respuesta a tratamiento. Se compara con examen de abril de 2018.

HALLAZGOS:
Vía aérea principal permeable. No se observa focos de condensación ni nódulos pulmonares. No se identifica derrame pleural. Grandes vasos mediastínicos permeables y de calibre normal. Reservorio de quimioterapia en región pectoral derecha, con extremo distal de catéter en vena cava superior. Corazón de tamaño normal, no se observa derrame pericárdico. No se identifica adenopatías. Esqueleto torácico sin lesiones traumáticas o infiltrativas.

IMPRESIÓN:
Sin evidencias de diseminación secundaria.